Informe de TC de tórax

Hallazgos:
Tráquea y bronquios principales permeables. No se observa focos de condensación en forma bilateral. Cuatro pequeños nódulos entre 2 y 5 mm de diámetro en el lóbulo superior derecho. Nódulo de 4 mm en segmento anteromedial de lóbulo inferior izquierdo. Densidad nodular plana en la cisura menor, de aspecto benigno. Pequeña banda densa paracisural de aspecto residual en el lobulo inferior izquierdo. No se observa derrame pleural. Corazón de tamaño normal. No se observa derrame pericárdico. No se identifican linfonodos mediastínicos mayores de 10 mm de diámetro. Aorta de calibre normal. En cortes superiores de abdomen se identifica aumento de infiltración grasa hepática, compatible con esteatosis.

Impresión:
Nódulos pulmonares de aspecto indeterminado.